TOMOGRAFÍA COMPUTADA DE TÓRAX
HALLAZGOS: Árbol tráqueo-bronquial principal permeable. Tubo endotraqueal bien posicionado. Disminución del neumotórax izquierdo en comparación con examen previo, con reexpansión pulmonar parcial. La pleura visceral es fina. Tubo de drenaje pleural con extremo distal de ubicación subpleural apical izquierdo. Mediastino bien situado. Grandes vasos mediastínicos y aorta de trayecto y calibre normal. Condensación en ambos lóbulos inferiores, mayor que en examen previo, asociado a derrame pleural bibasal. Disminución de áreas de opacidad periféricas en vidrio esmerilado ubicadas en el LSD. Vía venosa subclavia derecha con extremo distal insinuado en aurícula derecha. Sonda enteral avanzada hasta abdomen. No se observa linfonodos mediastínicos aumentados de tamaño. Corazón de tamaño normal. Fracturas vertebrales dorsales bajas.
IMPRESIÓN: Disminucion de neumotorax izquierdo Condensacion pulmonar bibasal, asociado a derrame pleural bilateral leve. Tubo pleural apical izquierdo aparentemente subpleural.